Hallazgos: Árbol traqueo-bronquial principal permeable. Trazas de enfisema centroacinar. Pequeño foco de relleno alveolar y tenue vidrio esmerilado en la periferia del segmento lateral del lóbulo medio. Nódulo en vidrio esmerilado apical derecho de 6 mm (imagen 98). y otro subpleural de 5mm en la periferia del segmento lateral del LID (imagen 220).. Pequeño nódulo de 3 mm pericisural a izquierda (imagen 150), con el aspecto de un linfonodo intrapulmonar. Superficies pleurales y pericardio sin alteraciones. Corazón de tamaño normal. Pequeña calcificación del plano valvular aórtico. Grandes vasos mediastínicos de trayecto y calibre normales. Escasas placas ateromatosas calcificadas en el cayado aórtico. No se observan linfonodos mediastínicos aumentados de tamaño. Esqueleto torácico sin de lesiones traumáticas ni destructivas. Pequeño foco de enostosis en la apófisis lateral derecha del cuerpo vertebral de T10.
Impresión diagnóstica: Foco de relleno alveolar y tenue vidrio esmerilado en el lóbulo medio, que impresiona de aspecto inflamatorio - Infeccioso. Pequeños nódulos en vidrio esmerilado apical y basal derechos, que si bien pudieran tener un origen inflamatorio, considerar controlar. Mínima ateromatosis aórtica. Trazas de enfisema pulmonar.